Descripción de hallazgos:
Examen técnicamente adecuado, con buena opacificación de la arteria pulmonar y sus ramas. No se observa defectos de llene en el árbol arterial pulmonar compatibles con trombos. Tronco de la arteria pulmonar de 24 mm de diámetro. Cámaras cardiacas de tamaño conservado, con relación VD/VI < 1. Pericardio sin alteraciones. Restantes vasos mediastínicos sin alteraciones. Linfonodos mediastínicos de tamaño normal. Persisten linfonodos hiliares derechos aumentados de tamaño, hasta 12 mm. Derrame pleural laminar derecho. Árbol traqueo-bronquial principal permeable. Disminución de volumen del lóbulo superior izquierdo, asociado a bronquiectasias y relleno alveolar hacia el aspecto posterior, con una imagen aérea central y nódulos centrolobulillares periféricos de distribución en árbol en brote, sin cambios respecto a examen previo. También se observa nódulos centrolobulillares con imágenes en árbol en brote en los segmentos anterior y posterior del lóbulo superior derecho, segmentos superior y basal posterior del lóbulo inferior izquierdo y segmento lateral del lóbulo medio, sin cambios. Atelectasias de los segmentos basales del lóbulo inferior derecho. Ascenso del hemidiafragma derecho. Esqueleto torácico sin lesiones traumáticas ni infiltrativas evidentes.

Impresión diagnóstica:
Examen sin evidencia de tromboembolismo pulmonar. Bronquiolitis infecciosa bilateral de predominio en lóbulos superiores. Considerar TBC. Atelectasia lobar inferior derecha. Adenopatías hiliares. Derrame pleural laminar derecho.